HALLAZGOS:
Árbol traqueo-bronquial principal permeable. No se observa focos de condensación. Disminución de volumen de los lóbulos inferiores. Patrón reticular bilateral, mayor en pulmón derecho, de predominio subpleural y en lóbulos inferiores, asociado a bronquiectasias por tracción y escasas opacidades en vidrio esmerilado. No se observa panalización. En el lóbulo medio se observan 4 nódulos de hasta 4 mm. Superficies pleurales y pericardio sin alteraciones. Corazón de tamaño normal. Grandes vasos mediastínicos de trayecto y calibre normales. Aorta con calcificaciones parietales. Linfonodos mediastínicos de hasta 11 mm. Nódulos tiroideos en ambos lóbulos e istmo, de hasta 17 mm. Adelgazamiento del parénquima renal derecho de aspecto cicatricial. Aplastamiento de la plataforma superior de T12

IMPRESIÓN:
Enfermedad pulmonar difusa, con elementos de fibrosis, con patrón de posible UIP. Pequeños nódulos pulmonares en lóbulo medio. Bocio nodular. Ateromatosis aórtica.